TC de tórax

Descripción de hallazgos:
Árbol traqueo-bronquial principal permeable. Imagen nodular inespecífica de 4 mm en la pared derecha de la tráquea, que puede corresponder a secreciones. Pulmones adecuadamente insuflados, sin imágenes de condensación ni nódulos sospechosos. Superficies pleurales y pericardio sin alteraciones. Corazón de tamaño normal. Grandes vasos mediastínicos de trayecto y calibre normales. Arco aórtico con calcificaciones parietales. No se observan linfonodos mediastínicos aumentados de tamaño. Esqueleto torácico sin lesiones traumáticas ni infiltrativas evidentes. Masa heterogénea en la cabeza del páncreas. Quiste renal derecho.

Impresión:
Examen sin evidencia de diseminación secundaria.